TC de tórax

Hallazgos:
Se logra adecuado contraste a nivel de arteria pulmonar y ramas segmentarias. No se observan defectos de llene sugerentes de trombos. Arteria pulmonar a nivel de la bifurcación de calibre normal. Cámaras cardiacas de tamaño normal, sin desviación de septo y con relación VD/VI menor a 1. Árbol tráqueo-bronquial principal permeable. Grandes vasos mediastínicos de trayecto y calibre normal. Ateromatosis cálcica aortocoronaria. Pulmones bien insuflados, sin imágenes de condensación ni nódulos. Atelectasia subsegmentarias bibasales. Leve derrame pleural bilateral. No se observa linfonodos mediastínicos aumentados de tamaño.

Impresión diagnóstica:
Examen negativo para tromboembolismo pulmonar. Leve derrame pleural bilateral. Ateromatosis aortocoronaria.